TC DE TÓRAX

HALLAZGOS:
Tráquea y bronquios principales permeables. Estructuras vasculares mediastínicas de trayecto y calibre normales. No se observa linfonodos mediastínicos aumentados de tamaño. Corazón de tamaño normal. Pericardio fino. No se observan nódulos pulmonares sospechosos. No se observa derrame pleural. Pequeño nódulo calcificado de aspecto benigno pulmón derecho.

IMPRESIÓN:
Sin hallazgos patológicos significativos.